Tomografía computada de tórax
Hallazgos: Árbol traqueo-bronquial principal permeable. Cambios post quirúrgicos en el pulmón derecho, aparentemente lobectomía media e inferior. Enfisema paraseptal leve. Condensación masiforme hipodensa de gran parte del pulmón derecho, de menor volumen que en examen previo, actualmente sin extensión hiliar o mediastínicas, se acompaña de bronquios de morfología "arrosariada" y en este control respeta los planos adiposo extrapleural y del mediastino. También se observa condensaciones asociadas a bronquiolectasias en la regiones mediales de los lóbulos superiores. Disminución de los nódulos centrolobulillares del segmento anterior del lóbulo superior derecho, resolución del foco de relleno alveolar peribroncovascular del lóbulo inferior izquierdo y aparición de un pequeño foco de relleno alveolar derecho. Ha desaparecido el nódulo pulmonar sólido del segmento anterior del lóbulo superior izquierdo, mientras que ha aparecido pequeña opacidad nodular subpleural inferior izquierda de 11 mm y vidrio esmerilado en el segmento basal posterior del lóbulo inferior izquierdo Corazón de tamaño normal. Grandes vasos mediastínicos de trayecto y calibre conservados. Ateromatosis calcificada aortocoronaria. No se observan linfonodos mediastínicos aumentados de tamaño. Linfonodos de hasta 8 mm intercostales bajos derechos. Cambios degenerativos de la columna dorsal. Se identifica un área osteoblástica parcialmente delimitada en arco costal posterior de la séptima costilla, sin cambios significativos respecto estudio previo. No se observa fracturas.
Impresión diagnóstica: Cambios actínicos pulmonares mediales en los lóbulos superiores y condensación también de aspecto actínico posterior en el lóbulo superior derecho. Persisten signos de bronquiolitis infecciosa del pulmón derecho, de menor cuantía que en estudio previo. Ha aparecido foco de relleno alveolar derecho, opacidad nodular subpleural inferior izquierda y vidrio esmerilado en lóbulo inferior izquierdo, más posiblemente de etiología inflamatoria. Compromiso osteoblástico costal derecho, sin cambios. Ateromatosis aortocoronaria. Pequeñas adenopatías intercostales inferiores derechas, inespecíficas y sin cambios.